TC de tórax
Hallazgos: Árbol traqueo-bronquial principal permeable. Bronquiolectasias y atelectasia parcial del segmento medial del lóbulo medio. Nódulo sólido de 5 mm en el segmento ápico-posterior del lóbulo superior izquierdo (imagen 50), con una calcificación central, asociado a bandas parenquimatosas y bronquiolectasias por tracción, de aspecto cicatricial. Nódulos de 3 y 4 mm, uno de ellos subpleural, en el segmento apical del lóbulo superior derecho (imágenes 52 y 58). Nódulo pulmonar periférico de 7 mm, en el segmento anterior del lóbulo superior derecho (imagen 112). No se observa focos de condensación. No se observa derrame pleural ni neumotórax. Corazón de tamaño normal. Aorta torácica elongada, mide en su porción ascendente 37 mm y 27 mm en la porción descendente. Resto de grandes vasos mediastínicos de trayecto y calibre conservados. No se observa linfonodos hiliares ni mediastínicos aumentados de tamaño. Esqueleto torácico sin evidencia de lesión ósea traumática ni destructiva. Foco de enostosis en el cuerpo vertebral T11. Pequeña hernia hiatal por deslizamiento. Pequeños nódulos hipodensos tiroideos bilaterales.
Impresión: Atelectasia cicatricial parcial de lóbulo medio y lóbulo superior izquierdo. Nódulos pulmonares derechos de naturaleza indeterminada. Pequeña hernia hiatal.